TC de tórax

Hallazgos:
Árbol traqueo bronquial principal permeable. Pulmones sin imágenes de condensación ni nódulos sospechosos. Pequeños nódulos de 3 mm subpleural en el segmento apical del lóbulo superior derecho y en el segmento superior del lóbulo inferior derecho (imagen 150). Atelectasia subsegmentaria basal izquierda y en el lóbulo medio. No se observa derrame pleural. Corazón de tamaño normal. No se observa derrame pericárdico. Grandes vasos mediastínicos de trayecto y calibre normal. No se observa linfonodos mediastínicos aumentados de tamaño. Esqueleto torácico sin lesiones traumáticas ni infiltrativas evidentes, en particular, en ventana ósea, no se identifica fracturas costales. Espondilosis dorsal.

Impresión:
Sin hallazgos de significado patológico.